Informe de TC de tórax

Hallazgos:
Persiste el marcado ascenso del hemidiafragma derecho que ocupa parte del hemitórax izquierdo y determina moderado desplazamiento del mediastino hacia izquierda. Plano diafragmático visualizado parcialmente, no identificando engrosamientos nodulares ni imágenes categóricas de solución de continuidad. Moderado a severo derrame pleural derecho y leve izquierdo, ambos de mayor cuantía, asociando atelectasias del lóbulo medio, lóbulo inferior derecho y segmentos basales del lóbulo inferior izquierdo. Tráquea y bronquios principales izquierdos y bronquios fuente derecho permeables. Persiste compresión y marcada disminución de calibre de los bronquios segmentarios para lóbulo medio y lóbulo inferior derecho. No han aparecido imágenes de condensación. No se observan nódulos pulmonares sospechosos. No se identifica derrame pericárdico significativo. Corazón de tamaño normal. Calcificaciones en vasos coronarios. Grandes vasos mediastínicos de calibre normal. Aorta y arteria subclavia izquierda con placas ateromatosas parcialmente calcificadas. Origen común de la arteria carótida interna izquierda y del tronco braquiocefálico, como variante anatómica. No se observan linfonodos mediastínicos aumentados de tamaño. Esqueleto torácico sin lesiones infiltrativas ni destructivas evidentes. Cambios degenerativos multisegmentarios en columna torácica. Vía venosa yugular derecha, con extremo distal del catéter en vena cava superior.

Impresión:
Persiste el ascenso del hemidiafragma derecho, con moderado desplazamiento de las estructuras mediastínicas hacia contralateral. Aumento del derrame pleural en forma bilateral, siendo moderado-severo derecho y leve izquierdo, con mayor grado de atelectasia en ambos campos pulmonares. Ateromatosis aortocoronaria y de vasos supraaórticos.